Descripción de hallazgos: Examen técnicamente adecuado, con buena opacificación de la arteria pulmonar y sus ramas. Defectos de llene centrales, compatibles con trombos en forma bilateral, que a izquierda comprometen las arterias para el LSI y LII, con extensión segmentaria al apicoposterior y segmentos superior, lateral y posterior respectivamente. A derecha, compromete las ramas para los segmentos apical del LSD y segmento basal posterior y lateral. Tronco de la arteria pulmonar de 25 mm de diámetro. Cámaras cardiacas de tamaño conservado, con relación VD/VI < 1. Ateromatosis aortica, de troncos supraaorticos y coronarias. El resto de los grandes vasos mediastínicos sin alteraciones. No se observan linfonodos mediastínicos aumentados de tamaño. Leve derrame pleural bilateral asociado a atelectasias parciales pasivas bibasales. Atelectasia subsegmentaria basal derecha. Área de vidrio esmerilado en segmento basal lateral derecho, que puede corresponder a un área de infarto pulmonar. Pericardio sin alteraciones. Árbol traqueo-bronquial principal permeable. Pulmones adecuadamente insuflados, sin imágenes de condensación ni nódulos. Esqueleto torácico sin lesiones traumáticas ni infiltrativas evidentes.
Impresión: Tromboembolismo pulmonar agudo bilateral, multisegmentario. Área de vidrio esmerilado basal derecha, que puede corresponder a un infarto pulmonar. Leve derrame pleural bilateral, con atelectasias pasivas bibasales. Ateromatosis aorto coronaria.